Tomografía computada de tórax
Hallazgos: Árbol tráqueo bronquial principal permeable. Pulmones adecuadamente insuflados, sin imágenes de condensación. Imagen nodular en vidrio esmerilado, que mide 4 mm, en el segmento apical del LSD. Imágenes de reticulado bilateral, en lóbulos inferiores sin asociación a bronquiolectasias ni panal. Finas bandas atelectásicas basales izquierdas. Superficies pleurales y pericárdicas sin alteraciones. Corazón de tamaño normal. Vasos mediastínicos de trayecto y calibre conservado. Ateromatosis cálcica de vasos supra aórticos. Linfonodo subcarinal aumentado de tamaño mide 11.4 mm, mamario interno derecho de 8 mm y para cardiacos de 5 mm de diámetro menor Esqueleto torácico sin lesiones traumáticas ni infiltrativas evidentes. Calcificación mamaria derecha
Impresión: Nódulo en el LSD de naturaleza indeterminada. Adenopatías subcarinares, mamaria interna derecha y para cardiacas Tenue reticulado bibasal, considerar toxicidad por fármacos. Ateromatosis de vasos supra aórticos.